Hallazgos: Tubo endotraqueal con su extremo distal insinuándose en el bronquio principal derecho. Árbol traqueo bronquial principal permeable. Se obtiene adecuado contraste de la arteria pulmonar y de sus ramas lobares y segmentarias. Artefacto de movimiento lo que disminuye la sensibilidad del examen. El tronco de la arteria pulmonar mide 19 mm previo a su bifurcación. No se identifican defectos de llene sugerente de tromboembolismo pulmonar. Condensaciones multifocales con compromiso prácticamente completo del lóbulo inferior izquierdo y de la língula, con un pequeño foco en el segmento posterior del lóbulo superior derecho. Atelectasia pasiva del lóbulo inferior derecho por severa elevación del hemidiafragma derecho por ascitis. Leve derrame pleural izquierdo. Corazón de tamaño normal. Aorta de trayecto y calibre habitual, con finas placas de ateroma cálcico. No identifico linfonodos mediastínicos aumentados de tamaño. Árbol traqueo bronquial principal permeable.
Impresión: Examen negativo para tromboembolismo pulmonar. Neumonia multilobar, asociado a leve derrame pleural izquierdo. Atelectasia pasiva del lóbulo inferior derecho por severa elevación del hemidiafragma derecho. Tuboendotraqueal insinuado en bronquio derecho.